Informe de TC de tórax

Descripción de hallazgos:
Adecuado contraste de la arteria pulmonar y sus ramas principales. No se observa defectos de llene sugerentes de trombos en sus ramas principales. Tronco arterial pulmonar de calibre normal. Corazón de tamaño normal. No se observa derrame pericárdico. Aorta torácica de calibre conservado, con algunas calcificaciones parietales, así como en los troncos supraaórticos. Linfonodos mediastínicos de tamaño normal. No se observa derrame pleural. Vía aérea principal permeable. Nódulos sólidos de 6 mm en los segmentos anterior del lóbulo superior derecho y basal anteromedial del lóbulo inferior izquierdo. Pequeño nódulo paracisural de 4 mm en el segmento superior del lóbulo inferior derecho. No se observa focos de condensación. Esqueleto sin lesiones infiltrativas.

Impresión:
Sin evidencias de tromboembolismo pulmonar. Nódulos pulmonares bilaterales de naturaleza indeterminada. Ateromatosis aórtica.